Hallazgos:
Se logra adecuado contraste a nivel de arteria pulmonar y sus ramas segmentarias. Se identifican defectos de llene endoluminales compatibles con trombos a nivel de ramas segmentarias para el segmento anteromedial del LII, superior e inferior de la língula y una rama subsegmentaria para el segmento posterior del LSD. Se observa falta de representación de arteria interlobar derecha, asociada a falta de bronquios segmentarios del lóbulo inferior derecho y clips metálicos, compatibles con cambios postquirúrgicos. Arteria pulmonar de calibre normal, mide hasta 27 mm de diámetro máximo. La relación ventrículo derecho - ventrículo izquierdo es menor a 1 y no se observa desviación del tabique interventricular hacia la izquierda. Aorta torácica y troncos arteriales supra aórticos de calibre normal y permeables. Aorta elongada. Placas ateromatosas calcificadas en aorta torácica. Corazón de tamaño normal, sin derrame pericardico. Árbol tráqueo-bronquial principal de calibre normal y permeable. Disminución de volumen del pulmón derecho. No se observan signos de condensación. En el segmento posterior del LSD se observa nódulo de 13mm con clip quirúrgico, de aspecto cicatricial. Dos nódulos calcificados en el segmento ápicoposterior del LSI, de 3mm. En el segmento inferior de la língula se observa opacidad parcialmente definida, periférica, de 11mm, con algunas imágenes aéreas en su interior. No hay neumotórax. Leve derrame pleural derecho. No se observa linfonodos mediastínicos mayores a 10 mm.

Impresión diagnóstica:
Hallazgos compatibles con tromboembolismo pulmonar segmentario, sin signos de sobrecarga ventricular. Cambios postquirúrgicos en relación al lóbulo inferior derecho. Opacidad nodular en la língula de naturaleza indeterminada. Nódulos calcificados de aspecto benigno. Leve derrame pleural derecho. Ateromatosis cálcica de la aorta torácica.